Informe de TC de tórax
Hallazgos: Examen técnicamente adecuado, con buena opacificación de la arteria pulmonar y sus ramas. No se observa defectos de llene en el árbol arterial pulmonar compatibles con trombos de tipo agudo ni crónico. Tronco de la arteria pulmonar de 34 mm de diámetro. Cámaras cardiacas de tamaño aumentado, especialmente a expensas de las aurículas, con relación VD/VI mayor a 1. Leve derrame pericárdico. Ateromatosis de arterias coronarias. Aorta torácica permeable y de calibre conservado, con placas de ateroma parcialmente calcificadas parietales, así como en los troncos supraaórticos. Dilatación de la vena cava inferior y venas suprahepáticas. No se observa linfonodos mediastínicos aumentados de tamaño. Superficies pleurales sin alteraciones. Árbol traqueo-bronquial principal permeable. Pulmones sin imágenes de condensación ni nódulos sospechosos. Patrón de atenuación en mosaico pulmonar bilateral, con menor número estructuras vasculares en las áreas hipodensas. Acuñamiento del cuerpo vertebral L1. Marcapasos en región pectoral izquierda con electrodo en ventrículo derecho. Pequeña hernia hiatal por deslizamiento. Tiroides heterogénea, de aspecto nodular.
Impresión diagnóstica: Examen sin evidencias de tromboembolismo pulmonar. Signos de hipertensión pulmonar. Leve derrame pericárdico. Ateromatosis aortocoronaria. Pequeña hernia hiatal.